Informe de TC de tórax
Hallazgos: Arbol traqueo bronquial principal permeable. Enfisema pulmonar paraseptal y centroacinar. En algunas zonas, particularmente en las bases se asocia a vidrio esmerilado y retículo intralobulillar, con algunas bronquiolectasias por tracción lo que sugiere un componente de fibrosis asociado. En el segmento ápico posterior del lóbulo superior izquierdo se observa un nódulo de 5 mm de diámetro. En el segmento anterior del lóbulo superior izquierdo se observa otro nódulo de 5 mm de diámetro. En mediastino medio se observa una masa paratraqueal derecha y pretraqueal, cuyo diámetro máximo es de aproximadamente 4.2 cm, con aspecto de un conglomerado de adenopatías confluentes. En situación pre-carinal y subcarinal y aortopulmonar se observa algunos linfonodos de menor tamaño. Cámaras cardíacas de tamaño normal. Calcificaciones parietales aórticas y en arterias coronarias. No se observa derrame pleural.
Impresión: Conglomerado de adenopatías mediastínicas paratraqueal derecha. Enfisema pulmonar asociado a zonas de fibrosis pulmonar, sin atributos de especificidad. Ateromatosis cálcica aórtica y coronaria. Nodulos pulmonares de aspecto indeterminado.